Descripción de hallazgos: Se obtuvo buena representación del tronco y las ramas de la arteria pulmonar. No se observan defectos de llenado sugerentes de trombos. Calibre del tronco de la arteria pulmonar alcanza 3,2 cm. La relación entre el diámetro del ventrículo derecho y el ventrículo izquierdo es mayor a 1. Corazón de tamaño aumentado, con calcificaciones coronarias y de la válvula aórtica. No se observa derrame pericárdico significativo así como tampoco derrame pleural. Presencia de retículo inter e intralobulillar asociado a destrucción del espacio aéreo, algunas bronquiectasias por tracción, bulas apicales derechas de hasta 4 cm, con apariencia en “panal de abejas” en forma bilateral, más marcado a derecha. Condensaciones bibasales asociadas a disminución de volumen pulmonar de preferencia en lóbulos inferiores. Tubo endotraqueal con su extremo distal a 35 mm de la carina aproximadamente. Aorta abdominal, sus ramas principales y las arterias iliacas se observan de calibre conservado, con múltiples placas de ateroma calcificadas aortoilíacas. Se identifica estenosis de cerca de un 50% en origen de tronco celiaco, mayor al 50% en arteria mesentérica superior y también mayor al 50% en arteria renal izquierda. Sistema porto - espleno - mesentérico permeable. Estómago distendido, de pared fina con abundante aire en su interior. Asas de intestino delgado levemente distendidas, miden hasta 28 mm de diámetro, sin factor obstructivo evidente.
Impresión: Examen negativo para TEP. Condensaciones basales bilaterales de predominio izquierdo Disminución de volumen pulmonar con signos de fibrosis pulmonar asociada a bulas apicales derechas. Ateromatosis cálcica aortoilíaca con estenosis de 50% en tronco celíaco y mayor al 50% en arteria mesentérica superior y arteria renal izquierda. Cardiomegalia con signos de hipertensión pulmonar. .